Tomografía computada de tórax
Hallazgos: Árbol traqueo-bronquial principal permeable. Tenue enfisema pulmonar centrolobulillar. Nódulo pulmonar de 4 mm en segmento lateral del lóbulo medio (imagen 58, serie 1), sin cambios. Superficies pleurales y pericardio sin alteraciones. Corazón de tamaño normal. Grandes vasos mediastínicos de trayecto y calibre normales. No se observan linfonodos mediastínicos aumentados de tamaño. Tiroides de aspecto normal.
Impresión: Pequeño nódulo pulmonar estable en tamaño